Descripción de hallazgos:
Adecuado contraste de la arteria pulmonar y sus ramas. No se observan defectos de llenado compatibles con trombos de tipo agudo ni crónico. Tronco de la arteria pulmonar de calibre normal, mide 27 mm, relación TAP/Aorta mayor a 1. Cámaras cardíacas derechas muy dilatadas, con abombamiento hacia la izquierda de los septos interventricular interauricular, la pared lateral del VD impresiona aumentada de grosor. Leve cantidad de líquido pericárdico. Dilatación y reflujo de contraste a venas cava inferior y hepáticas. Linfonodos hiliares, lobares y segmentarios bilaterales aumentados de tamaño, especialmente a izquierda hasta 11 mm. Aorta torácica permeable, de trayecto y calibre conservado. Superficies pleurales sin alteraciones. Nódulos sólidos pulmonares de distribución aleatoria bilaterales, aproximadamente 10, el de mayor tamaño en la língula, de 7 mm. Foco de vidrio esmerilado subpleural en el segmento apical del lóbulo superior derecho, con algunas densidades centrolobulillares circundantes. Vía aérea principal permeable. Placa y tornillos de osteosíntesis en clavícula derecha. No se observa lesiones óseas de carácter agresivo.

Impresión:
Examen sin evidencias de tromboembolismo pulmonar. Signos de hipertensión pulmonar. Nódulos pulmonares bilaterales, de naturaleza indeterminada. Foco de vidrio esmerilado en el lóbulo superior derecho, inespecífico, pudiera ser de origen inflamatorio. Adenopatías hiliares bilaterales.